Hallazgos: Impactaciones mucosas en bronquios segmentarios y subsegmentarios bilaterales de predominio derecho. También en el bronquio para lóbulo medio.Tenues nódulos centrolobulillares y zonas de vidrio esmerilado peribroncovasculares bilaterales, de predominio en lóbulos superiores. No se aprecia imagen de condensación. Atelectasias subsegmentarias en língula, lóbulo medio y lóbulos inferiores. Enfisema centrolobulillar y paraseptal aislado. No se identifican nódulos mayores de 5 mm. Corazón de tamaño normal. No se observa derrame pleural ni pericárdico. Grandes vasos mediastínicos de trayecto conservado. No se identifica linfonodos mediastínicos aumentado de tamaño. No se aprecian lesiones óseas traumáticas recientes ni de aspecto agresivo.
Impresión diagnóstica: Impactaciones mucosas segmentarias - subsegmentarias bilaterales asociadas a opacidades en vidrio esmerilado que pudiesen tener origen inflamatorio - infeccioso. Enfisema pulmonar y atelectasias subsegmentarias bilaterales.